Hallazgos: Árbol tráqueo-bronquial principal permeable. Pequeño traqueocele posterolateral derecho. Grandes vasos mediastínicos de trayecto y calibre normal. Pulmones bien insuflados, sin imágenes de condensación ni nódulos. No se observa derrame pleural. No se observa linfonodos mediastínicos aumentados de tamaño. Corazón de tamaño normal.
Impresión diagnóstica: Examen sin hallazgos patológicos significativos.